Informe de TC de tórax
Descripción de hallazgos: Cambios postquirúrgicos de mastectomía derecha. Árbol traqueobronquial principal permeable. En control actual se observa cavitación de la mayoría de los múltiples nódulos pulmonares bilaterales de distribución aleatoria, que comprometen todos los segmentos pulmonares. El nódulo de mayor tamaño descrito en el segmento basal lateral del LII, actualmente cavitado, conserva un diámetro máximo de 21 mm (imagen 254). En el pulmón derecho los de mayor tamaño miden hasta 20 mm, a modo ejemplo en el segmento anterior del lóbulo superior (imagen 160) y en el segmento basal posterior del lóbulo inferior (imagen 226). Corazón de tamaño normal. No se identifican imágenes de condensación. No se observa derrame pleural. Pericardio sin alteraciones. Corazón de tamaño normal. Grandes vasos mediastínicos de trayecto y calibre conservados. Placas ateromatosas hipodensas parcialmente calcificadas en aorta torácica. Pequeña adenopatía hiliar derecha de 10 mm. No se observan otros linfonodos mediastínicos aumentados de tamaño. Pequeño linfonodo paracardíaco derecho sus de 4 mm, sin cambios. No se observan lesiones infiltrativas evidentes en esqueleto torácico Tiroides de aspecto heterogéneo, con nódulos hipodensos bilaterales de hasta 11mm a izquierda. Nódulo suprarrenal izquierdo, sin cambios.
Impresión diagnóstica: Múltiples metástasis pulmonares de primario conocido, que en control actual en su mayoría muestran cavitación. Adenopatía hiliar derecha, indeterminada. Ateromatosis aórtica Nódulos tiroideos Nódulo suprarrenal izquierdo, sin cambios.